Tomografía computada de tórax

Hallazgos:
Árbol tráqueo-bronquial principal permeable. Grandes vasos mediastínicos de trayecto y calibre normal. Pulmones bien insuflados, sin imágenes de condensación, ya no son visibles los nódulos respecto a estudio previo. Atenuación del parenquima inhomogenea, posiblemente por areas de atropamiento aereo. No se observa derrame pleural. Adenopatías mediastínicas paratraqueales inferiores y subcarinales de hasta 15 mm de diámetro mayor, han disminuido significativamente de tamaño. Ya no se ve adenopatias hiliares. Corazón de tamaño normal.

Impresión:
Control de Sarcoidosis, con disminución de tamaño de adenopatías mediastínicas, regresión de las hiliares y resolución del compromiso micronodular pulmonar.